Informe de TC de tórax

Hallazgos:
Árbol traqueo-bronquial principal permeable. No observo focos de condensación. Nódulo sólido de 5 mm en el segmento lingular inferior (imagen 200). Nódulo sólido de 4mm en el segmento basal posterior de lóbulo inferior izquierdo (imagen 276). Banda atelectásica en língula y segmentos basales de lóbulos inferiores. No se observa derrame pleural. Superficies pleurales y pericardio sin alteraciones. Corazón de tamaño normal. Grandes vasos mediastínicos de trayecto y calibre normales. Aorta con calcificaciones parietales. No se observan linfonodos mediastínicos aumentados de tamaño.

Impresión:
Pequeños nódulos pulmonares sólidos de naturaleza indeterminada.